TC DE TÓRAX
HALLAZGOS: Artefacto de movimiento respiratorio. Vía aérea principal permeable. Condensación parcial de los lóbulos inferiores, mayor a izquierda. Leve derrame pleural izquierdo. Neumotórax laminar apical derecho. Escasas imágenes de enfisema paraseptal en los lóbulos superiores. Grandes vasos mediastínicos de calibre conservado, con placas de ateroma parietales aórticas. Corazón globalmente aumentado de tamaño. Prótesis valvular aórtica. Linfonodos mediastínicos de tamaño normal. Aumento de tamaño de la glándula tiroides, con un nódulo heterogéneo de 21 mm en el lóbulo izquierdo. Algunas burbujas de gas en mediastino anterior y partes blandas de la pared torácica a nivel de la línea media, de aspecto post quirúrgico. Alambres de cerclaje esternales continuos. Electrodos epicárdicos. Clips metálicos en plano cutáneo de la línea media. Fracturas costales de aspecto antiguo a izquierda. Imagen esclerótica de aproximadamente 7 mm en cuerpo vertebral T7.
IMPRESIÓN DIAGNÓSTICA: Condensación parcial de los lóbulos inferiores. Derrame pleural leve a izquierda. Ateromatosis cálcica aórtica. Cardiomegalia. Nódulo tiroideo izquierdo. Mínimo neumotórax derecho.